Informe de TC de tórax

Hallazgos:
Examen técnicamente adecuado, con buena opacificación de la arteria pulmonar y sus ramas. No se observan defectos de llene en el árbol arterial pulmonar compatibles con trombos. Tronco de la arteria pulmonar de 32 mm de diámetro, sin cambios respecto a estudios previos. Restantes grandes vasos mediastínicos sin alteraciones. Cámaras cardiacas de tamaño conservado, con relación VD/VI < 1. Pericardio sin derrame. Ateromatosis coronaria. No se observan linfonodos mediastínicos ni hiliares aumentados de tamaño. Tubo endotraqueal con su extremo a 49 mm de la carina. Ocupación por contenido hipodenso del lumen de bronquios subsegmentarios del lóbulo superior derecho, especialmente de los segmentos posterior y apical. El resto del árbol traqueo-bronquial principal se encuentra permeable. Persiste el compromiso atelectásico de ambos lóbulos inferiores y ha aumentado el compromiso del lóbulo superior derecho. Leve aumento del derrame pleural bilateral. Catéteres venosos y sonda transesofágica sin cambios de posición. Esqueleto torácico sin lesiones traumáticas ni infiltrativas evidentes.

Impresión diagnóstica:
Examen sin evidencias de tromboembolismo pulmonar. Persistencia del compromiso atelectásico de ambos lóbulos inferiores y aumento del compromiso del lóbulo superior derecho. Leve aumento del derrame pleural bilateral. Resto sin cambios.